Informe de TC de tórax
Hallazgos: Árbol tráqueo-bronquial principal permeable. Grandes vasos mediastínicos de trayecto y calibre normales. Atelectasia del segmento apical del lóbulo superior izquierdo y parte del segmento superior del inferior asociado a opacidades en vidrio esmerilado compatible con secuela actínica. No se observa derrame pleural ni neumotórax. No se observa linfonodos mediastínicos aumentados de tamaño. Corazón de tamaño normal. Esclerosis del cuerpo vertebral de C6 sospechoso de una metástasis blástica.
Impresión: Lesión blástica del cuerpo vertebral de C6 que puede corresponder a un implante secundario. Secuela actínica en el pulmón izquierdo.